TOMOGRAFÍA COMPUTADA DE TÓRAX
DESCRIPCIÓN DE HALLAZGOS: Tráquea y bronquios principales permeables, con algunas secreciones en el lumen. Pulmones adecuadamente insuflados. No se observan focos de condensación. En el segmento basal anterior del lóbulo inferior derecho se observa nódulo alargada de 5 mm ubicado adyacente a la cisura mayor, que puede corresponder a linfonodo intrapulmonar (Imagen 117). Pleura y pericardio impresionan normales. Corazón de tamaño normal. Grandes vasos mediastínicos de calibre y trayecto normal. Tejido tímico en mediastino anterior. Linfonodos mediastínicos e hiliares de aspecto y tamaño normal. Esqueleto torácico sin lesiones traumáticas ni infiltrativas evidentes.
IMPRESIÓN DIAGNÓSTICA: Sin evidencias de diseminación tumoral en tórax.